Informe de TC de tórax

Antecedentes clínicos de neumonía vs neo en control. EPD con patrón posible UIP. Se dispone de tomografía computada previa del 10 de julio del 2018 para comparar. Hallazgos. Tráquea y bronquios de calibre normal, permeables. Persiste foco condensante en segmentos basal anterior y lateral del lóbulo inferior derecho, con espesores de 31 mm en la actualidad que no ha variado significativamente respecto del control previo. Presenta áreas de menor atenuación en su espesor. El área de mayor vascularización compromete el aspecto lateral del segmento basal anterior, próximo a la cisura. Opacidad marginal en vidrio esmerilado, sin cambios. No se han agregado nuevas focos de condensación ni nódulos satélites. Persiste alteración arquitectura pulmonar caracterizada por patrón reticular fino de distribución preferente subpleural y predominio en lóbulos inferiores. No se observa derrame pleural derecho en la actualidad. Corazón de tamaño y configuración normales. Arteria pulmonar de calibre normal. Leve dilatación de arterias bronquiales, prominente a derecha. Aorta de calibre normal, elongada. No se identifican adenopatías mediastínicas. Esófago sin lesiones. Pared torácica continua. No se han agregado lesiones óseas.

Impresión:
Persistencia de foco condensante del lóbulo inferior derecho, lo que sugiere neoplasia de crecimiento lepídico. Resolución del derrame pleural derecho. Enfermedad pulmonar intersticial con patrón de posible UIP, que ha permanecido morfológicamente estable.